Informe de TC de tórax
Descripción de hallazgos: Árbol tráqueo bronquial principal permeable. No se visualizan signos de condensación. Cambios postquirúrgicos pulmón derecho caracterizados por algunas bandas parenquimatosas densas. En relación al segmento basal posterior derecho se ha hecho evidente un nódulo sólido de 11 mm (imagen 83), adyacente a los cambios quirúrgicos previamente descritos. Superficies pleurales y pericardio sin alteraciones. Corazón de tamaño normal. Disminución de calibre de la vena yugular izquierda y vena innominada con presencia de algunas venas colaterales, sin cambios respecto a examen previo. No se observan linfonodos mediastínicos aumentados de tamaño. Fractura antigua en el séptimo arco costal posterior derecho. Reservorio de quimioterapia pectoral derecho con su extremo distal en vena cava superior.
Impresión: Nódulo pulmonar basal derecho, con mayor probabilidad una lesión metastásica.